TC de tórax
Descripción de hallazgos: Grandes vasos mediastínicos de calibre y trayecto normales. En particular no se identifican imágenes que sugieran disección aórtica ni hematomas murales. Tampoco se identifican placas de ateroma en la aorta y troncos supraaórticos y arterias coronarias. Cámaras cardiacas de tamaño conservado, con relación VD/VI < 1. No se observan defectos de llene evidente leves en el tronco ni la bifurcación de la arteria pulmonar en este estudio no dirigido. Tronco de la arteria pulmonar de 25 mm de diámetro. Árbol traqueo-bronquial principal permeable. Pulmones sin imágenes de condensación ni nódulos mayores de 5 mm. Opacidades basales posteriores bilaterales de aspecto hipoventilatorio. Superficies pleurales y pericardio sin alteraciones. No hay signos de derrame. No se observa linfonodos mediastínicos aumentados de tamaño. Esqueleto torácico sin lesiones destructivas ni infiltrativas evidentes.
Impresión: Examen sin evidencias de disección aórtica.